TC DE TÓRAX

DESCRIPCIÓN DE HALLAZGOS:
Examen limitado técnicamente por falta de opacificación de la arteria pulmonar, en estas condiciones: No se observan defectos de llene categóricos en el árbol arterial pulmonar sugerentes de trombos. Tronco de la arteria pulmonar de 21 mm de diámetro. Cámaras cardiacas de tamaño conservado, con relación VD/VI < 1. Grandes vasos mediastínicos sin alteraciones. No se observan adenopatías mediastínicas. Disminución del derrame pleural loculado a derecha, identificándose abundante enfisema en su interior, con engrosamiento pleural asociado. El de derrame pleural izquierdo no presenta variaciones significativas. Atelectasias en lóbulos inferiores, sin cambios. Pulmones sin imágenes de condensación ni nódulos sospechosos. Corazón de tamaño normal. Pericardio sin alteraciones. Esqueleto torácico sin lesiones.

IMPRESIÓN DIAGNÓSTICA:
Examen técnicamente limitado, sin evidencias de tromboembolismo pulmonar. Disminución del derrame loculado derecho, actualmente con abundante enfisema en su interior. Leve derrame pleural izquierdo con engrosamiento pleural, sin cambios. Atelectasias bibasales.